Hallazgos: Árbol traqueo-bronquial principal permeable. Leve engrosamiento bronquial. Resolución significativa de los dos nódulos pulmonares que se controlan, en particular el nódulo del lóbulo inferior derecho ya no se aprecia, persistiendo sólo una pequeña área focal de vidrio esmerilado, de aspecto residual. El nódulo pulmonar del lóbulo superior derecho, que medía 9 mm, ha disminuido significativamente de tamaño, siendo actualmente de 3 mm. El nódulo de 5 mm del segmento anterior del lóbulo superior izquierdo, también ha disminuido de tamaño, actualmente mide 2 mm. No han aparecido nuevos nódulos pulmonares. También se ha resuelto la banda atelectásica del lóbulo superior izquierdo. Trazas de enfisema centrolobulillar. Grandes vasos mediastínicos de calibre y trayecto conservados. Tronco de la arteria pulmonar de 22 mm de diámetro. Superficies pleurales y pericardio sin alteraciones. Corazón de tamaño normal. No se identifican linfonodos mediastínicos ni hiliares mayores de 10 mm. Esqueleto torácico sin lesiones traumáticas ni destructivas.
Impresión: Resolución del nódulo pulmonar de mayor tamaño y significativa disminución de tamaño de los restantes, lo que sugiere su origen inflamatorio-infeccioso. Trazas de enfisema pulmonar.